Tomografía computada de tórax

Descripción de hallazgos:
Vía aérea principal permeable. Engrosamiento parietal bronquial difuso. No se observan focos de condensación. Enfisema centrolobulillar leve. No se observan nódulos sospechosos en este examen. Nódulo benigno paramediastínico izquierdo sin cambios Atelectasias subsegmentarias del lóbulo medio y de ambos lóbulos inferiores. No se observa derrame pleural. Cardiomegalia. Calcificaciones coronarias. Grandes vasos del mediastino de calibre normal, permeables. Calcificaciones aórticas y supraaórticas. Cambios post quirúrgicos de cirugía de revascularización miocárdica. No se identifican adenopatías del mediastino. Dilatación esofágica, similar que en examen previo. No se observan lesiones óseas destructivas.

Impresión:
Examen sin evidencias de diseminación torácica. Ateromatosis aorto-coronaria y de vasos supraaórticos. Enfisema pulmonar leve.